Descripción de hallazgos: Árbol traqueo bronquial principal permeable, con secreciones en su interior, en tráquea y bronquios fuentes. No se observan imágenes de condensación. Nódulo calcificado en el lóbulo inferior derecho de 3 mm, benigno. Superficie pleural y pericardio sin alteraciones. Silueta cardiaca de tamaño normal. Stent en arteria coronaria izquierda y derecha. Grandes vasos mediastínicos de calibre y trayecto conservado. No se observan linfonodos mediastínicos aumentados de tamaño. Esqueleto torácico sin lesiones destructivas.
Impresión diagnóstica: Examen sin evidencias de diseminación de primario conocido.